Antecedentes clínicos: Neoplasia renal metastásica. Síndrome febril. Obs foco pulmonar.
Hallazgos: Tráquea y bronquios permeables. Nódulos pulmonares bilaterales. Masa pulmonar en el lóbulo inferior izquierdo, lobulada, de 59 cm de diámetro. No se observan focos de condensación. Superficies pleurales sin engrosamientos o derrame. Aorta torácica y arteria pulmonar de calibre conservado. Corazón de tamaño normal. No se observan adenopatías hiliares o mediastínicas. Linfonodos retrocrural levemente aumentado de tamaño, mide 7 mm. Linfonodos cervicales inferiores y axilares normales. Estructura ósea sin lesiones destructivas o infiltrativas.
Impresión: Examen sin hallazgos sugerentes de compromiso infeccioso en el tórax. Metástasis pulmonares.